Informe de TC de tórax
Hallazgos: Árbol traqueo-bronquial principal permeable. Pulmones sin imágenes de condensación ni nódulos pulmonares. Superficies pleurales y pericardio sin alteraciones. Corazón de tamaño normal. Calcificaciones en arterias coronarias. Grandes vasos mediastínicos de trayecto y calibre normales. Algunas placas ateromatosas calcificadas en el arco aórtico. No se observa linfonodos mediastínicos aumentados de tamaño. Esqueleto torácico sin lesiones destructivas. Acentuados cambios degenerativos glenohumerales derechos. Nódulos tiroideos hipodensos bilaterales. Hernia hiatal por deslizamiento, con ascenso del fondo y parte del cuerpo gástrico al tórax o.
Impresión diagnóstica: Hernia hiatal. Ateromatosis aortocoronaria. Nódulos tiroideos.